TC de tórax
Hallazgos: Traquea y bronquios permeables. Secreciones bronquiales. Parénquima pulmonar sin focos de condensación ni nódulos de 3 mm. Leve enfisema pulmonar centro lobulillar en los lóbulos superiores. Opacidades lineales de aspecto atelectásico basal posterior bilateral. No se observa derrame pleural. La aorta ascendente mide 37 mm y la aorta descendente 30 mm. El tronco de la arteria pulmonar principal mide 30 mm. Corazón de tamaño normal. Pericardio sin alteraciones. Ateroesclerosis aórtica y de arterias coronarias. Linfonodos hiliares y mediastínicos normales.
Impresión: Enfisema pulmonar. Ateroesclerosis aórtica y de arterias coronarias.